Descripción de hallazgos:
Bronquiectasias bilaterales con algunos tapones mucosos más evidentes en segmento anterior del LSD y segmento anterior del LID. Algunas opacidades centrilobullillares agrupadas y en árbol en brote, principalmente en lóbulos superiores y lóbulo medio. Atelectasia del lóbulo medio y língula, también con bronquiectasias en el espesor de estos. Atelectasia del segmento basal medial derecho y en menor magnitud del segmento anterior del LSD Grandes vasos mediastínicos de trayecto y calibre normales. No se observan condensaciones ni derrame pleural. Corazón de tamaño normal. No se observan adenopatías mediastínicas. No se visualizan lesiones óseas toráxicos traumáticas o destructivas.

Impresión diagnóstica:
Bronquiectasias bilaterales centrales y periféricas asociadas a atelectasias de lóbulos superiores y lóbulo medio.